INFORME DE TC DE TÓRAX
HALLAZGOS: Examen técnicamente adecuado, con buena opacificación de la arteria pulmonar y sus ramas. No se observan defectos de llene en el árbol arterial pulmonar compatibles con trombos. Tronco de la arteria pulmonar de 29,4 mm de diámetro. Cámaras cardiacas de tamaño conservado, con relación VD/VI < 1. Grandes vasos mediastínicos de calibre conservado. Ateromatosis calcificada aórtica, coronaria y de los vasos supraaórticos, sin cambios. No se observan linfonodos mediastínicos aumentados de tamaño. No se identifica derrame pleural ni pericárdico. Vía aérea principal permeable, con tubo traqueostomía con su extremo distal a 42 mm de la carina. Ascenso del hemidiafragma derecho, posiblemente secundario atelectasia. Atelectasia parcial del lóbulo inferior derecho. Atelectasias subsegmentarias izquierdas. Condensación de aspecto nodular en el lóbulo superior derecho, de menor tamaño que en examen anterior, actualmente mide 7 mm (imagen 109). La masa mediastínica ha disminuido de tamaño, mide aproximadamente 38 en el eje axial. Sonda enteral avanzada abdomen. Columna torácica con cambios degenerativos. Engrosamiento de las glándulas suprarrenales, sin cambios.
IMPRESIÓN: Examen negativo para TEP. Atelectasia parcial de lóbulo inferior derecho. Atelectasias subsegmentarias izquierdas. Condensación de aspecto nodular derecha de menor tamaño en estudio previo. Tumor mediastínico de menor tamaño en estudio anterior. Ateromatosis aorto-coronaria de vasos supraaórticos.